TOMOGRAFÍA COMPUTADA DE TÓRAX

HALLAZGOS:
Árbol tráqueo-bronquial principal permeable. No se observa imágenes de condensación. Bandas atelectásicas bibasales. Nódulos calcificados benignos, previamente descritos (imagen 66 e imagen 136) y nódulo sólido en LSD, sin cambios (imagen 144) No han aparecido nódulos sospechosos. Engrosamientos pleurales bilaterales y calcificaciones compatibles con cambios post pleurodesis, sin variaciones. Pericardio sin alteraciones. Corazón de tamaño normal. Ateromatosis de aorta, de vasos supraaórticos y arterias coronarias. Placa ateromatosa parcialmente calcificada y estenosis mayor al 75% en origen de la arteria subclavia derecha, con adecuado flujo hacia distal, sin cambios significativos. El linfonodo retrotraqueal derecho de similar tamaño (10 mm). Aumento de tamaño de las adenopatías axilares izquierdas, las cuales miden 19,13 y 11 mm (versus 19, 7 y 10 mm, respectivamente). Adenopatía retrocrural derecha de 7 mm, sin cambios. Aumento de tamaño de la adenopatía hiliar derecha de 10 a 12 mm. Esqueleto óseo torácico sin evidencias de lesiones óseas traumáticas ni destructivas. Espondilosis dorsal multisegmentaria. Tornillo de osteosíntesis en cabeza humeral derecha. Reservorio de quimioterapia en región pectoral izquierda con extremo distal en el tronco venoso braquiocefálico izquierdo.

IMPRESIÓN DIAGNÓSTICA:
Control de Ca ovárico, con aumento en el tamaño de las adenopatías axilares izquierdas y de la adenopatía hiliar derecha. Ateromatosis aórtica, de vasos supraaórticos y coronarios, con estenosis significativa de arteria subclavia derecha. Resto del estudio sin cambios significativos.